TC DE TÓRAX
DESCRIPCIÓN DE HALLAZGOS: Reservorio de quimioterapia en pared torácica derecha, catéter con extremo distal en aurícula derecha. Árbol traqueo-bronquial principal permeable. No se observa imágenes de condensación ni nódulos sospechosos. Superficies pleurales y pericardio sin alteraciones. Corazón de tamaño normal. Grandes vasos mediastínicos permeables. Dilatación de la aorta torácica en todos sus segmentos, especialmente en la porción ascendente, mide 42 mm, similar a estudio previo. Placas ateromatosas aorto-coronarias. Linfonodo retrotraqueal de 7 mm, sin cambios. Esqueleto torácico sin lesiones traumáticas ni infiltrativas evidentes. Espondilosis dorsal.
IMPRESIÓN: Examen sin hallazgos de diseminación torácica. Dilatación aórtica. Resto sin cambios.